Tomografía computada de tórax
Descripción de hallazgos: Árbol tráqueo-bronquial principal permeable. Grandes vasos mediastínicos de trayecto y calibre normales. Placas de ateroma calcificadas en aorta y arterias coronarias. No se observa focos de condensación. Enfisema paraseptal en lóbulo superior derecho. Finas bandas atelectásicas en língula y lóbulo inferior izquierdo. Nódulo de 4 mm en segmento basal posterior del lóbulo inferior derecho. Nódulo de 2 mm en el segmento anterior del lóbulo superior izquierdo. Nódulo de 4 mm en el segmento lingular inferior. Pequeños nódulos calcificados bilaterales, benignos. No se observa derrame pleural ni neumotórax. No se observa linfonodos mediastínicos aumentados de tamaño. Corazón de tamaño normal. Tiroides difusamente aumentada de tamaño, con numerosos nodulos y algunas calcificaciones, presenta extensión al mediastino. Imágenes hipodensas hepáticas, la mayor de 9 mm en el segmento VII, compatibles con quistes. Hernia de la pared abdominal paramediana derecha supraumbilical con contenido adiposo.
Impresión: Enfisema pulmonar. Nódulos pulmonares de naturaleza indeterminada. Ateromatosis cálcica aórtica y de arterias coronarias. Bocio multinodular con componente intratorácico. Hernia de la pared abdominal sin signos de complicación.